Hallazgos:
Árbol traqueo bronquial permeable. Bronquiectasias en el segmento anterior del LSI. No se observa focos de condensación. Dos nódulos pulmonares, ya descritos previamente, uno de 3 mm en segmento apical del LSD (imagen 73) y el segundo de 4 mm en el segmento apicoposterior del LSI (imagen 75), sin cambios. No se observa derrame pleural. Corazón de tamaño normal. Pericardio sin alteraciones. Grandes vasos de calibre y trayecto conservados. Calcificaciones parietales en vasos supraaórticos, aorta y arterias coronarias. No se observa linfonodos mediastínicos aumentados de tamaño Espondilosis dorsal. No se observa lesiones óseas infiltrativas. Nódulo tiroideo derecho de 6mm, parcialmente calcificado.

Impresión diagnóstica:
Pequeños nódulos pulmonares sin variaciones respecto a estudio previo Bronquiectasias en lóbulo superior izquierdo. Ateromatosis aortocoronaria. Nódulo tiroideo derecho.